HALLAZGOS:
Árbol traqueo-bronquial central permeable. Secreciones en el bronquio lobar inferior derecho. Opacidades en vidrio esmerilado bilaterales, de distribución en parche y predominio periférico, hacia los lóbulos superiores. Estas opacidades se asocian a engrosamiento septal, constituyendo zonas de patrón "en empedrado". Moderado a severo derrame pleural bilateral, mayor a derecha. Atelectasia de los lóbulos inferiores y lóbulo medio. Superficies pleurales y pericardio sin alteraciones. Corazón aumentado de tamaño a expensas de las aurículas. Ateromatosis de arterias coronarias. Grandes vasos mediastínicos de trayecto y calibre normales. Ateromatosis aortica y de troncos supraaórticos. Linfonodo mediastínico paratraqueal inferior derecho de 12 mm. Tiroides aumentada de tamaño, con múltiples nódulos, uno de ellos se extiende al mediastino anterior. Esqueleto torácico sin lesiones traumáticas ni infiltrativas evidentes. Signos de edema del tejido adiposo subcutáneo de la pared torácica posterior,

IMPRESIÓN DIAGNÓSTICA:
Opacidades en vidrio esmerilado bilaterales que pueden traducir edema o ser de origen neoplásico. Moderado a severo derrame pleural bilateral, mayor a derecha. Adenopatías paratraqueal inferior derecha. Bocio multinodular. Ateromatosis aortocoronaria y de vasos supraaórticos. Cardiomegalia.